Hallazgos: Traquea y bronquios permeables, de calibre normal. No se observan focos de condensación ni nódulos mayores de 5 mm. Superficies pleurales normales, sin derrame. Aorta torácica y arteria pulmonar de calibre conservado. El tronco de la arteria pulmonar mide 23 mm. Corazón de tamaño normal. Linfonodos hiliares y mediastínicos de tamaño normal. No se identifican lesiones óseas.
Impresión: Examen sin hallazgos patológicos.